Descripción de hallazgos:
Examen limitado por artefacto de movimiento respiratorio Vía aérea principal permeable. Tubo traqueal bien situado. Atelectasia de los lóbulos inferiores, en el segmento basal posterior del lóbulo inferior izquierdo se observa un área hipodensa pequeña de 11 mm. Los nódulos pulmonares evaluables permanecen de similar tamaño. No se observa derrame pleural. Bocio nodular. Grandes vasos mediastínicos permeables y de calibre conservado. Placas de ateroma calcificadas parietales aórticas. Corazón de tamaño normal, no se observa derrame pericárdico. Esófago dilatado en su porción distal, con contenido líquido. Reservorio de quimioterapia con extremo de catéter en orejuela derecha y catéter central izquierdo con extremo distal en vena cava superior. No se observaron adenopatías mediastínicas, pequeñas adenopatías cervicales inferiores izquierdas. Lesión insuflante del 9no arco costal posterior derecho, sin cambios.

Impresión diagnóstica:
Atelectasia de los lóbulos inferiores, en el lóbulo inferior izquierdo con pequeña área de menor densidad en el segmento basal posterior, que puede ser de origen infeccioso. El resto del examen sin cambios significativos.